TC DE TÓRAX
HALLAZGOS: Artefactos de movimiento y adquisición espirada. En estas condiciones se observa. Árbol tráqueo-bronquial principal permeable. Grandes vasos mediastínicos de trayecto y calibre normal. Aorta ascendente mide 31 mm, descendente mide 26 mm, y tronco arteria pulmonar 30 mm. Ateromatosis cálcica aórtica y coronaria. Pulmones no demuestran un foco de condensación. Desapareció el foco de condensación descrito en examen previo. Han aumentado las áreas en vidrio esmerilado posiblemente debido a hipoinsuflación. Zonas de reticulo periférico y engrosamiento septal bilateral. No se demuestran elementos de fibrosis categórica. No se observa nódulo descrito en examen previo. No se observa derrame pleural. Placas pleurales bilaterales. No se observa linfonodos mediastínicos aumentados de tamaño. Foco de consolidación ósea en 7° costilla derecha. Corazón de tamaño normal.
IMPRESIÓN: Signos de enfermedad pulmonar intersticial sin cambios significativos al comparar con estudio anterior. No se observan imágenes de neumonía. Ateromatosis cálcica aortica y coronaria. Fractura de 7º costilla derecha, en fase de consolidación.